DESCRIPCIÓN DE HALLAZGOS: Aorta y arteria pulmonar de calibre normal, escasa calcificación del arco aórtico. No hay adenopatías mediastínicas. Corazón de tamaño normal. Pulmones bien insuflados, sin imágenes de condensación ni nódulos, tampoco observo signos de fibrosis. Vía aérea central permeable. Escasos nódulos calcificados pulmonares.
IMPRESIÓN: Sin hallazgos de significado patológico.